Informe de TC de tórax

Antecedentes:
Dolor crónico escapular y paravertebral.

Hallazgos:
Tráquea y bronquios principales permeables, con engrosamiento difuso de las paredes bronquiales. No se identifica lesiones nodulares pulmonares ni áreas de condensación. Leve enfisema pulmonar paraseptal. No hay evidencias de derrame pleural. Corazón de tamaño normal. Arteria pulmonar de calibre normal. Aorta de calibre normal. No se identifican adenopatías en mediastino. En ventana ósea no se observa lesiones traumáticas ni destructivas.

Impresión:
Leve enfisema pulmonar.